TC de tórax

Hallazgos:
Árbol tráqueo-bronquial principal permeable. Tubo endotraqueal con lumen distal proximal a la carina. Grandes vasos mediastínicos de trayecto normal. Catéter subclavio izquierdo con lumen distal en vena cava superior derecha. Pulmones disminuidos de volumen. Extensas áreas de panalizacion con bronquiectasias por tracción y patrón reticular que presenta gradiente craneo caudal y en eje axial es de predominio subpleural. Focos de consolidación del espacio aéreo de predominio peribronquial asociado a áreas parcheadas en vidrio esmerilado en ambos pulmones. No se observa derrame pleural. Linfonodos mediastínicos de predominio paratraqueal con diámetro en el eje corto de hasta 9 mm. Corazón de tamaño normal. Aorta con calcificaciones parietales. Tronco de arteria pulmonar prominente mide hasta 32 mm de diámetro.

Impresión:
Enfermedad pulmonar difusa fibrotica compatible con UIP. El compromiso en vidrio esmerilado y los focos de condensación pueden guardar relación con una exacerbación de su cuadro pulmonar de base o con cuadro infeccioso multifocal. Ateromatosis aortica. Signos de Hipertension pulmonar. Tubo endotraqueal y cateter venoso subclavio izquierdo bien posicionados.